TOMOGRAFÍA COMPUTADA DE TÓRAX
HALLAZGOS: Se observan dos tubos de drenaje en el hemitórax derecho, bien situados en el espacio pleural, sin cambios respecto a examen previo. Persiste de similar cuantía el derrame pleural bilateral, que a derecha se asocia a engrosamiento y realce pleural. Ha disminuido el neumotórax derecho, al comparar con examen previo, y actualmente es de leve cuantía. En el parénquima, se aprecia extensa condensación del lóbulo medio y lóbulo inferior derecho, en relación a este último se observa una colección hidroaérea intraparenquimatosa, de 5 x 4.5 cm, que presenta tenue realce periférico e impresiona en continuidad con el derrame pleural, sin variaciones. Persisten opacidades parcheadas en vidrio esmerilado en el lóbulo superior izquierdo, que impresionan sin cambios significativos, sin embargo han aparecido opacidades de similares características en el lóbulo superior derecho. Condensación atelectásica basal izquierda, sin cambios. Corazón de tamaño normal. Leve derrame pericárdico, que ha disminuido. Linfonodos mediastínicos paratraqueales derechos aumentados de tamaño. En este control ya no se observa enfisema en la pared torácica derecha. Tubo endotraqueal con extremo distal a 2,7 cm de la carina.
IMPRESIÓN DIAGNÓSTICA: Empiema derecho y absceso pulmonar derecho sin cambios. Se mantienen sin variaciones condensaciones en lóbulo medio e inferior derechos. Leve neumotórax derecho, que ha disminuido al comparar con examen previo. Tubos de drenaje pleural derechos. Han aparecido nuevas opacidades en vidrio esmerilado en el lóbulo superior derecho, posiblemente de origen infeccioso.